TOMOGRAFÍA COMPUTADA DE TÓRAX

DESCRIPCIÓN DE HALLAZGOS:
Condensación y atelectasia del lóbulo inferior derecho. Bandas atelectásicas basales izquierdas. Leve derrame pleural derecho y mínimo a izquierda. Sutura metálica en el lóbulo inferior derecho. Tenue opacidad pulmonar bilateral en vidrio esmerilado sin cambios. Formaciones quísticas bilaterales de hasta 55mm. Nódulos pulmonares bilaterales sin cambios. Árbol tráqueo-bronquial principal permeable. Bronquiectasias cilíndricas y varicosas aisladas bilaterales. Grandes vasos mediastínicos de trayecto y calibre normales. El tronco de la arteria pulmonar mide 24mm. No se observa linfonodos mediastínicos aumentados de tamaño. Corazón de tamaño normal. Catéter de quimioterapia con su extremo distal en vena cava superior.

IMPRESIÓN:
Condensación del lóbulo inferior derecho. Leve derrame pleural bilateral. Resto de estudio sin cambios significativos respecto a estudio previo.